Tomografía computada de tórax

Hallazgos:
Vía aérea central permeable. En el parénquima pulmonar ha disminuido el engrosamiento nodular de las cisuras y subpleural. Los nódulos macroscopicos también han disminuido de tamaño, a modo de ejemplo un nódulo ovalado el espesor de la cisura izquierda mide 8 mm y en el estudio previo medía 11 mm (imagen 143). No se observa lesiones pulmonares nuevas. Corazón y grandes vasos mediastino de calibre y trayecto normal. Los ganglios de la región prevascular y subcarinal han disminuido significativamente, actualmente no superan los 5 mm, mientras en el estudio previo alcanzaban 10 mm. No hay derrame pleural, ni derrame pericárdico. Compromiso esquelético metastásico difuso, que respecto a estudio previo presenta un mayor grado de esclerosis, lo que sugiere cambios reparativos.

Impresión diagnóstica:
Neoplasia diseminada, muestran disminución de compromiso pulmonar intersticial y de los nódulos pulmonares , sin aparición de nuevas lesiones. Disminución de tamaño de los ganglios mediastínicos. Compromiso secundario óseo difuso con mayor grado de esclerosis, lo que puede representar cambios reparativos.